INFORME DE TC DE TÓRAX

HALLAZGOS:
Tráquea y bronquios principales permeables. No se identifica condensación ni nódulos pulmonares sospechosos. Pequeños nódulos pulmonares de 2 mm en el lóbulo inferior derecho. Corazón de tamaño normal. Pericardio sin alteraciones. Grandes vasos mediastínicos de calibre conservado, permeables. El tronco de la arteria pulmonar mide 24 mm. Linfonodos mediastínicos menores de 10 mm. Linfonodo hiliar izquierdo de 6 mm. Tiroides aumentada de tamaño, con imágenes hipodensas bilaterales, en el lóbulo izquierdo miden hasta 12 mm. No se identifica lesiones óseas destructivas. Pequeña hernia hiatal por deslizamiento.

IMPRESIÓN:
Bocio nodular, que se sugiere caracterizar con ultrasonido.